TC de tórax
Descripción de hallazgos: La traquea y los bronquios principales permeables. En el lóbulo superior derecho, segmento posterior se encontró una opacidad pulmonar en banda, que mide 2.3 x 1 cm, presenta una calcificación excéntrica y bordes ligeramente espiculados, se asocia a una dilatación focal bronquial y retracción de la pleura adyacente. En este mismo lóbulo hay una pequeña bula de 10 mm. En el lóbulo superior izquierdo hay una cicatriz parenquimatosa periférica plana. En el resto del parénquima pulmonar no observo signos de enfermedad difusa ni fibrosis. En el mediastino no hay adenopatías, la aorta y la arteria pulmonar son de calibre normal. Corazón de tamaño normal. No hay derrame pleural ni pericárdico.
Impresión: La opacidad descrita en el lóbulo superior derecho plantea como primera posibilidad una lesión residual, retráctil, sin embargo dado que tiene bordes espiculados se recomienda controlar con tomografía computada en 3-6 meses. No observo signos de enfermedad pulmonar difusa.